Informe de TC de tórax
Descripción de hallazgos: Árbol traqueo-bronquial principal permeable. Engrosamiento bronquial subsegmentario en los lóbulos inferiores. Múltiples opacidades parenquimatosas en vidrio esmerilado, de predominio periférico y peribroncovasculares bilaterales, en todos los lóbulos pulmonares, con focos de condensación subpleurales y mayor en los lóbulos inferiores, con signos de organización. No se observa derrame pleural. Corazón de tamaño normal. Superficie pericárdica sin alteraciones. Grandes vasos mediastínicos de trayecto y calibre normales. No se observan linfonodos mediastínicos ni axilares aumentados de tamaño. En el esqueleto torácico no se observan lesiones óseas destructivas. Cambios degenerativos vertebrales dorsales.
Impresión: Neumonía multifocal, hallazgos altamente sospechosos de neumonía COVID 19.